Informe de TC de tórax
Hallazgos: Árbol tráqueo-bronquial principal permeable. No se observa focos de condensación. Pequeños nódulos pulmonares subpleurales derechos calcificados de hasta 3 mm, benignos. Nódulo pulmonar subpleural parcialmente calcificado de 5 mm en segmento basal lateral del lóbulo inferior derecho, sin variaciones respecto a examen previo. Bandas densas de aspecto cicatricial en língula y lóbulos inferiores, sin cambios. No se observa derrame pleural. Pequeña calcificación pleural derecha a nivel del atrio izquierdo, sin cambios. Grandes vasos mediastínicos de trayecto y calibre normales, con algunas placas de ateroma parietales parcialmente calcificadas aórticas. Linfonodos mediastínicos de tamaño normal. Pequeños linfonodos calcificados hiliares derechos. Corazón de tamaño normal.
Impresión: Nódulos derechos de aspecto benigno, sin cambios. Ateromatosis cálcica aórtica.